Hallazgos: Corazón y vasos del mediastino de calibre y trayecto normales. Mínimo derrame pericárdico. No observo derrame pleural. Tráquea y bronquios principales permeables. No han variado los nódulos de 2 mm del lóbulo medio, no se observa nódulos pulmonares sospechosos. Mínimo enfisema en los lóbulos superiores. No observo derrame pleural, ni pericárdico. Superficies pleurales normales. No hay lesiones óseas de tipo sospechosas. Nódulos tiroideos. Catéter de reservorio con extremo distal en vena innominada, la que se encuentra muy disminuida de calibre, posiblemente por trombosis crónica.
Impresión diagnóstica: Sin evidencias de diseminación torácica de primario conocido.